TC de tórax
ANTECEDENTES CLINICOS: No consignados en orden medica. HALAZGOS: Arbol traqueobronquial principal permeable. Parenquima pulmonar con bandas cicatriciales en ambos apices pulmonares. Nodulos calcificados en lobulos superior e inferior derecho, el mayor de 5 mm de diámetro, asociado a bandas cicatriciales en el segmento superior del LID. Grandes vasos mediastinicos de calibre y trayecto conservado. Placas de calcio en el territorio de la coronaria izquierda. Adenopatías calcificadas pretraqueal superior, subcarinal e hiliar derechos, la mayor de 5 mm de diámetro. Corazón de tamaño normal. Superficies pleurales y pericardica sin alteraciones. No se observa derrame pleural. Esqueleto torácico sin alteraciones. Nódulo tiroideo izquierdo de 10 mm como hallazgo incidental.
Impresión: Imágenes parenquimatosas de aspecto secuelar, posiblemente por TBC.